Tomografía computada de tórax
Descripción de hallazgos: Árbol traqueo-bronquial principal permeable. Aumento de diámetro traqueal. No se identifica imágenes de condensación ni nódulos sospechosos. Atelectasia basal derecha que compromete los segmentos basal posterior y basal lateral con broncograma aéreo. Bandas atelectásicas lingulares y basales izquierdas. Derrame laminar derecho. Corazón de tamaño normal. Extensas calcificaciones del anillo aórtico y arterias coronarias. Grandes vasos mediastínicos de calibre y trayecto conservados. Aorta elongada, con ateromatosis calcificada aórtica y de vasos supraaórticos. No se observa linfonodos mediastínicos aumentados de tamaño. Osteopenia difusa y cambios degenerativos de la columna dorsolumbar. No se observan lesiones óseas infiltrativas evidentes. Cambios degenerativos de articulaciones glenohumerales. Hernias diafragmáticas posteriores con contenido adiposo. Tiroides estructura levemente heterogénea. Quistes hepáticos y renales.
Impresión: Atelectasia basal derecha. Derrame pleural marginal derecho. Ateromatosis aórtica y coronaria.